Informe de TC de tórax
Hallazgos: Se logra adecuado contraste a nivel de arteria pulmonar y ramas segmentarias. No se observan defectos de llene sugerentes de trombos. Arteria pulmonar a nivel de la bifurcación de calibre normal, mide 25 mm Cámaras cardiacas de tamaño normal, con relación VD/VI menor a 1. Árbol tráqueo-bronquial principal permeable. Endoprótesis a nivel del arco aórtico con extremo proximal distal a la arteria carótida común izquierda y su extremo distal se ubica a la altura del disco intervertebral T9. No se observan flap de disección, hematoma intramural ni ulcera penetrante.. Pulmones bien insuflados, sin imágenes de condensación. No se observa derrame pleural. No se observa linfonodos mediastínicos aumentados de tamaño.
Impresión diagnóstica: Endoprotesis aortica, sin evidencias de complicación.